TC de tórax
Hallazgos: Vía aérea principal permeable, con engrosamiento difuso de las paredes bronquiales. No se observa focos de condensación. Algunas densidades centrolobulillares bilaterales, de predominio en lóbulo medio, língula y lóbulo inferior izquierdo, de significativa menor cuantía que en examen previo. Pequeños focos de relleno alveolar periféricos en el segmento lateral del lóbulo medio y lingular inferior, también de menor tamaño. Imagen quística de pared bien definida de 17 mm en el segmento superior del lóbulo inferior izquierdo, presente en examen previo, sin cambios significativos, de aspecto secuelar. No se observa derrame pleural ni neumotórax. Disminución de calibre de la vena innominada, sugerente de trombosis crónica asociada a presencia vasos colaterales en la pared torácica izquierda. Restantes vasos del mediastino calibre normal. Corazón de tamaño normal. Mínima cantidad de líquido pericárdico. No se observa adenopatías mediastínicas ni axilares. Esqueleto torácico sin lesiones destructivas.
Impresión: Significativa disminución de signos inflamatorios bronquiales bilaterales y de pequeños focos de relleno alveolar del lóbulo medio y língula. Resto sin cambios.